Descripción de hallazgos:
Esófago está severamente dilatado en toda su extensión, con contenido hidroaéreo formando un nivel casi en la totalidad de su lumen. Mide 10 x 9 cm en sus diámetros antero posterior y transverso. Su borde posterior contacta con la pared torácica posterior derecha, generando fenómenos atelectásicos y oclusión bronquial del segmento basal posterior del lóbulo inferior derecho. Tráquea retraída hacia la derecha y posterior, sin disminución significativa de su calibre. No se observa imágenes de condensación ni nódulos sospechosos. Atelectasia pasiva compresiva parcial del lóbulo inferior izquierdo. No se observa derrame pleural. Corazón de tamaño normal. Pericardio sin alteraciones. Grandes vasos de calibre y trayecto conservados. Mínimas calcificaciones del arco aórtico. No se observan linfonodos mediastínicos aumentados de tamaño. Espondilosis dorsal leve. No se observan lesiones óseas infiltrativas. Sonda enteral con extremo distal en duodeno.

Impresión:
Severa dilatación esofágica en toda su extensión, el cual presenta abundante contenido hidroaéreo, generando fenómenos de compresión de parénquima pulmonar y vía aérea a nivel del lóbulo inferior derecho. Ateromatosis aórtica leve.